Antecedentes: Tumor renal operado. Se cuenta con tomografía de agosto de 2018.
Descripción de hallazgos: Vía aérea principal permeable. No se observa focos de condensación ni nódulos pulmonares. Persisten algunas opacidades lineales, en vidrio esmerilado y reticulares periféricas en las bases pulmonares, que se mantienen en adquisición en prono. No se observa derrame pleural. Grandes vasos mediastínicos permeables y de calibre conservado. Corazón de tamaño normal, no se observa derrame pericárdico. Linfonodos hiliares y mediastínicos normales. Esqueleto torácico sin lesiones de aspecto agresivo.
Impresión: Signos de enfermedad pulmonar intersticial leve. Sin evidencias de diseminación secundaria.